TC de tórax
Descripción de hallazgos: Vía aérea principal permeable. No se observa focos de condensación pulmonares ni nódulos sospechosos. Persisten las opacidades reticulares del segmento apical de lóbulo superior derecho, sin cambios respecto estudio previo. No se observa derrame pleural ni neumotórax. Corazón de tamaño normal. No se observa derrame pericárdico. Timo aumentado de tamaño, menor que en estudio previo. Grandes vasos mediastínicos de calibre y tamaño normal. No se observan linfonodos aumentados de tamaño. Esqueleto torácico sin lesiones destructivas evidentes.
Impresión: Sin evidencia de diseminación torácica.